TC DE TÓRAX
DESCRIPCIÓN DE HALLAZGOS: Aorta permeable y de calibre normal, sin imágenes espontáneamente hiperdensas en el lumen ni flap de disección. Orígenes de troncos supraaórticos, tronco celíaco, arteria mesentérica superior y arterias renales permeables. Arteria pulmonar permeable y de calibre normal, mide 25 mm. No se observan defectos de llene sugerentes de trombos en sus ramas principales ni segmentarias. Cámaras cardiacas de tamaño normal, con relación VD/VI menor a 1. Árbol tráqueo-bronquial principal permeable. Pulmones bien insuflados, sin imágenes de condensación. No se observa derrame pleural ni neumotórax. No se observa linfonodos mediastínicos aumentados de tamaño.
IMPRESIÓN: Examen sin hallazgos patológicos.